TC DE TÓRAX
DESCRIPCIÓN DE HALLAZGOS: Examen técnicamente adecuado, con buena opacificación de la arteria pulmonar y ramas principales. No se identifican defectos de llene en árbol arterial sugerentes de tromboembolismo. Corazón de tamaño normal, con adecuada relación VD/VI. Tronco de la arteria pulmonar de 20 mm. Aorta torácica de calibre normal en todos sus segmentos, con algunas placas parietales calcificadas, al igual que en algunos troncos supraaórticos. Superficies pleurales y pericardio sin alteraciones. Vía aérea central principal permeable. Parénquima pulmonar con múltiples opacidades nodulares centrolobulillares, imágenes de opacidad en vidrio esmerilado y pequeños focos de relleno alveolar multifocales y de distribución predominante peribroncovascular. Las áreas parenquimatosas con mayor compromiso se asocian a engrosamiento bronquial. No identifico adenopatías mediastínicas. Esqueleto torácico sin lesiones agresivas. Fractura y aplastamiento del cuerpo vertebral de T12. Pequeña hernia hiatal por deslizamiento.
IMPRESIÓN: Estudio negativo para tromboembolismo pulmonar. Múltiples opacidades centrolobulillares, en vidrio esmerilado y pequeños focos de relleno alveolar multifocales de aspecto inflamatorio infeccioso (Neumonía multifocal). Ateromatosis aórtica y de troncos supraaórticos. Hernia hiatal.